Tomografía computada de tórax

Hallazgos:
Vía aérea principal permeable. Numerosos focos parcheados bilaterales de vidrio esmerilado mal definidos, que se distribuyen predominantemente en ambos lóbulos superiores y regiones perihiliares. Hacia la base izquierda se aprecian algunas de mayor densidad. Pequeño nódulo sólido de 3 mm en el segmento lateral del lóbulo medio y otro de 3 mm en el lóbulo inferior derecho. No se observan focos de condensación ni neumotórax. No se aprecia derrame pleural. Grandes vasos mediastínicos de trayecto y calibre normales. Cámaras cardíacas de tamaño normal. No se observa derrame pericárdico. Linfonodos mediastínicos aumentados en número. Se identifica uno a nivel subcarinal que mide hasta 10 mm en su diámetro menor. Fractura en el arco anterior de la 5° costilla derecha.

Impresión:
Opacidades en vidrio esmerilado inespecíficas bilaterales, posiblemente de origen inflamatorio. Dos pequeños nódulos pulmonares derechos de naturaleza indeterminada. Fractura costal derecha.